Descripción de hallazgos: Árbol traqueo-bronquial principal permeable. Foco de condensación subpleural en el segmento basal lateral del lóbulo inferior derecho, marginado por opacidades en vidrio esmerilado, sin imágenes que sugieran cavitación. No se observan otros focos de condensación ni nódulos de carácter sospechoso. No se observa derrame pleural ni neumotórax. Pericardio sin alteraciones. Corazón de tamaño normal. Grandes vasos mediastínicos de trayecto y calibre normales, segmento proximales de la arteria pulmonar permeables. No se observan linfonodos mediastínicos aumentados de tamaño. Adenopatía hiliar inferior derecha de 9 mm Esqueleto torácico sin lesiones traumáticas ni infiltrativas evidentes.
Impresión: Foco de condensación periférico del lóbulo inferior derecho, sugerente de foco neumónico. Adenopatía hiliar derecha posiblemente reactiva.